HALLAZGOS:
Vía aérea principal permeable. No se observan focos de condensación. Opacidades reticulares pulmonares bilaterales de distribución periférica, con escasas bronquioelectasias por tracción, sin áreas de panalización. Opacidad focal subpleural de 10 mm en el segmento posterior del lóbulo superior derecho No se observa derrame pleural ni neumotórax. Grandes vasos mediastínicos de calibre conservado, con escasas calcificaciones parietales aórticas. Corazón de tamaño normal. Stent en arteria descendente anterior. Linfonodos mediastínicos de tamaño normal. Disminución de altura del cuerpo vertebral L2.

IMPRESIÓN:
Signos de enfermedad pulmonar difusa con escasos elementos de fibrosis. Pequeña opacidad focal subpleural en el segmento posterior de LSD, de naturaleza indeterminada.